Tomografía computada de tórax

Hallazgos:
Pequeñas áreas de consolidación peribronquiales en segmentos basales del lóbulo inferior izquierdo, y periférica en segmento basal posterior y medial del lóbulo inferior derecho, con respecto al estudio previo hay menores áreas de consolidación y éstas han cambiado de posición (patrón migratorio). Persisten nódulos alargados, calcificados en el segmento apical-posterior del lóbulo superior izquierdo y lingular superior. No hay adenopatías mediastínicas. Corazón y grandes vasos de calibre y trayecto normal. No hay derrame pleural ni pericárdico. No observo lesiones óseas.

Impresión:
Pequeños focos periféricos y centrales de consolidación, de patrón migratorio respecto de estudio previo. Nódulos pulmonares calcificados, estables.